Tomografía computada de tórax
Hallazgos: Árbol traqueo-bronquial principal permeable. Pulmones adecuadamente insuflados, sin imágenes de condensación ni nódulos. Bandas atelectásicas bibasales, mayores a izquierda. Opacidades reticulares periféricas en zonas de declive, posiblemente hipoventilatorias. Superficies pleurales y pericardio sin alteraciones. Corazón de tamaño normal. Grandes vasos mediastínicos de trayecto y calibre normales. No se observan linfonodos mediastínicos aumentados de tamaño. Esqueleto torácico sin lesiones destructivas. En la pared costo dorsal posterior izquierda, en situación paramediana, se observa una imagen redondeada alargada de 11 x 2 cms, sugerente de hematoma, sin signos de extravasación de medio de contraste.
Impresión: Colección de partes blandas dorsal posterior izquierda, sin signos de sangrado activo. Atelectasias bibasales.